TC de tórax

Hallazgos:
Árbol tráqueo-bronquial principal permeable. Grandes vasos mediastínicos de trayecto y calibre normal, con algunas placas calcicas parietales en arco áortico. Nódulo mal delimitado en la región central del LM, de 9 mm. Leve enfisema paraseptal y centrolobulillar, de predominio en ápices pulmonares. Bandas atelectásicas bibasales. No se observa derrame pleural. No se observa linfonodos mediastínicos aumentados de tamaño. Corazón de tamaño normal.

Impresión diagnóstica:
Nódulo del lóbulo medio. Enfisema pulmonar.